Informe de TC de tórax
Descripción de hallazgos: Tráquea y bronquios principales permeables. No se observan focos de condensación pulmonar. Tampoco lesiones sugerentes de laceración. No se identifican nódulos pulmonares sospechosos. No se observa derrame pleural. Grandes vasos mediastínicos de trayecto y calibre normales. Corazón de tamaño normal. Mínimo derrame pericárdico, laminar. No se identifican linfonodos mediastínicos ni hiliares aumentados de tamaño. No se observa rasgo de fractura agudo.
Impresión: Examen sin evidencia de lesión traumática aguda.